Tomografía computada de tórax

Hallazgos:
Artefacto de movimiento. Tráquea y bronquios principales permeables. Leves cambios cicatriciales apicales derechos. No se observan imágenes de condensación ni nódulos sospechosos. Atelectasias subsegmentarias bibasales. Linfonodo en la cisura menor. Superficies pleurales y pericardio sin alteraciones. Corazón levemente aumentado de tamaño . Gruesas calcificaciones en la válvula aórtica. Placas de ateroma en la pared aórtica y arterias coronarias. Grandes vasos mediastínicos de trayecto normal. La aorta ascendente mide hasta 49 mm y la arteria pulmonar 28 mm. No se observan linfonodos mediastínicos mayores de 10 mm. Linfonodo paratraqueal calcificado. Fracturas costales antiguas en séptimo a décimo arco costal posterior izquierdo. No se observan otras lesiones traumáticas ni de aspecto agresivo.

Impresión:
Examen sin hallazgos sugerentes de diseminación en el tórax. Aneurisma de aorta ascendente. Valvulopatía aórtica. Ateromatosis aórtica y coronaria.